Tomografía computada de tórax
Hallazgos: Árbol traqueo-bronquial principal permeable. Áreas nodulares tenues en vidrio esmerilado mal delimitado en el lóbulo inferior derecho de 12 mm y lóbulo inferior izquierdo de 20 mm. (imagen 128) . Leve derrame pleural derecho y laminar izquierdo. Corazón de tamaño normal. No se observa derrame pericárdico. Grandes vasos mediastínicos del trayecto y calibre normales. Ateromatosis coronaria. Linfonodos mediastínicos paratraqueales inferiores y subcarinales de hasta 9 mm. Adenopatías hiliares derechas de hasta 13 mm. Esqueleto torácico sin lesiones traumáticas ni destructivas. Reservorio de quimioterapia en tercio superior del hemitórax derecho con extremo distal en aurícula derecha.
Impresión diagnóstica: Tenue opacidad nodular en vidrio esmerilado en ambos lóbulos inferiores, sugerente de focos inflamatorio - Infecciosos. Leve derrame pleural derecho y laminar izquierdo. Adenopatías hiliares derechas. Ateromatosis coronaria.